Tomografía computada de tórax

Descripción de hallazgos:
Árbol tráqueo bronquial sin alteraciones. En segmento anterior del lóbulo superior derecho se observa una opacidad periferica lobulillar de 15 mm de diámetro, algo aplanada. No se observan otros nódulos. No se observan focos de condensación. No observo derrame pleural ni neumotórax. Vasos mediastínicos sin alteraciones. No observo adenopatías mediastínicas. Corazón de tamaño normal. Válvula de derivación ventrículo peritoneal por pared torácica anterior.